Hallazgos: Vía aérea principal permeable. Leve engrosamiento bronquial. No se observa focos de condensación. Enfermedad pulmonar difusa caracterizada por retículo periférico de predominio en los lóbulos inferiores, con escasas bronquiolectasias por tracción, acompañado de un patrón de atenuación en mosaico pulmonar bilateral, con opacidades en vidrio esmerilado parcheadas y algunos lobulillos de menor densidad, especialmente en los lóbulos inferiores, que no se acentúan en adquisición en espiración. La extensión del compromiso en general impresiona estable, sin embargo, han aumentado las opacidades en vidrio esmerilado levemente. No se observa nódulos sospechosos. Pequeños nódulos calcificados bilaterales, benignos. No se observa derrame pleural. Grandes vasos mediastínicos permeables. Aumento de calibre del tronco arteria pulmonar, mide 35 mm. Calcificaciones parietales aórticas y en troncos supraaórticos. Corazón de tamaño normal. No se observa derrame pericárdico. Linfonodos mediastínicos paratraqueales superiores bilaterales e inferiores derechos, subcarinales e hiliares bilaterales aumentados de tamaño hasta 12 mm, pero de menor tamaño que en examen previo (previo hasta 14, estudio no contrastado). No se observa adenopatías axilares. Esqueleto torácico sin lesiones infiltrativas.
Impresión diagnóstica: Disminución de tamaño de las adenopatías hiliares y mediastínicas. Enfermedad pulmonar difusa con fibrosis, con patrón inconsistente con UIP, con leve aumento del vidrio esmerilado. Ateromatosis aórtica. Dilatación del tronco de la arteria pulmonar.